Tomografía computada de tórax
Hallazgos: Vía aérea principal permeable. Secreciones bronquiales. Bronquiectasias por tracción extensas de distribución asimétrica,con mayor compromiso del pulmón derecho, predominan en lóbulos superiores y regiones medias, se asocian a engrosamiento reticular peribroncovascular parcheado bilateral y algunos focos de panal en la base derecha. No se observa condensaciones ni nódulos de carácter sospechoso. Pequeños nódulos calcificados bilaterales, benignos. Superficies pleurales y pericardio sin alteraciones. Grandes vasos mediastínicos calibre conservado. Ateromatosis aórtica, de troncos supraaórticos y coronarias. Corazón de tamaño normal. Adenopatías paratraqueales inferiores derechas No se observa lesiones óseas destructivas en el esqueleto torácico. Cambios degenerativos e incurvación escoliótica dorsal de convexidad derecha.
Impresión: Enfermedad pulmonar intersticial con fibrosis avanzada, no UIP, considerar neumonitis por hipersensibilidad crónica dentro de los diagnósticos diferenciales. Ateromatosis aórtica y coronaria. Adenopatías mediastínicas.